Hallazgos:
Árbol traqueo bronquial principal permeable. Persisten los signos de una enfermedad pulmonar intersticial sin cambios significativos al comparar con estudio anterior. No se observan focos de condensación, nódulos ni aumento de las imágenes de aspecto fibroso. Persiste un patrón de atenuación en mosaico que sugiere atrapamiento aéreo, sin cambios. No se observan nódulos mayores de 4 mm. Superficies pleurales y pericardio sin alteraciones. Corazón de tamaño normal. Calcificaciones en la válvula mitral, en aorta, coronaria izquierda y troncos supraaorticos sin cambios. No se observan linfonodos mediastínicos mayores de 10 mm. Esqueleto torácico óseo, sin lesiones traumáticas ni infiltrativas.

Impresión diagnóstica:
Enfermedad pulmonar intersticial, con signos de fibrosis, inconsistente con UIP, sin cambios significativos respecto a examen previo.